TC de tórax

Hallazgos:
Tráquea y bronquios principales permeables. Escasas secreciones en tráquea y bronquio fuente izquierdo. Múltiples nódulos pulmonares bilaterales de distribución aleatoria y de distintos tamaños, los cuales han aumentado en tamaño, número y signos de cavitación. A modo de ejemplo los nódulos de mayor tamaño miden aproximadamente 12 mm en el segmento medial del lóbulo medio y otros de 13 mm en los segmentos anterior y medial del lóbulo inferior derecho y 13 mm en língula. No se observa focos de condensación. Superficie pleural y pericárdica sin alteraciones evidentes. Leve aumento de algunas adenopatías paraesofágicas, que miden hasta 15 mm. Cambios degenerativos de columna dorsal. No se identifican lesiones óseas infiltrativas evidentes. Catéter venoso de quimioterapia derecho, con extremo distal de catéter en aurícula derecha.

Impresión:
Aumento del tamaño y número de los nódulos pulmonares bilaterales metastásicos. Adenopatías mediastínicas, que han aumentado discretamente de tamaño.